INFORME DE TC DE TÓRAX
HALLAZGOS: Corazón y vasos mediastínicos de calibre y trayecto conservados. No observo masas ni adenopatías hiliares ni mediastínicas. La vía aérea central es permeable, no hay bronquiectasias. Parénquima pulmonar de volumen y arquitectura conservados, sin áreas de consolidación ni signos de enfermedad pulmonar intersticial. Las superficies pleurales, y el pericardio no muestran alteraciones.
IMPRESIÓN: Tomografía computada tórax sin hallazgos de significado patológico.